Informe de TC de tórax

Hallazgos:
Árbol traqueo bronquial principal permeable. No se observan imágenes de condensación ni nódulos mayores a 3 mm. Superficies pleurales y pericardio sin alteraciones. Corazón de tamaño normal. Grandes vasos mediastínicos de trayecto y calibre conservado. No se observan linfonodos mediastínicos ni hiliares mayores a 10 mm. Esqueleto torácico sin lesiones traumáticas ni infiltrativas evidentes.

Impresión diagnóstica:
Examen sin hallazgos patológicos.